TC de tórax

Hallazgos:
Examen limitado por artefacto de movimiento. Tráquea y bronquios principales permeables. Concavidad de la pared posterior de la tráquea, que se encuentra en contexto de hipoventilación. Opacidades en vidrio esmerilado mal definidas en ambos ápices pulmonares. Mínimo derrame pleural bilateral. Fina banda atelectásica basal derecha. Focos de condensación atelectasicos basales bilaterales. No se observa nódulos pulmonares sospechosos. Corazón de tamaño aumentado, principalmente a expensas de las cavidades derechas, con marcada dilatación de la aurícula derecha. Leve a moderado derrame pericárdico. El tronco de la arteria pulmonar mide 24 mm. Grandes vasos mediastínicos de trayecto y calibre normales. Leve ateromatosis calcificada aórtica. No se observan linfonodos mediastínicos mayores a 10 mm. Leves cambios degenerativos de la columna dorsal.

Impresión:
Signos de hipertensión pulmonar. Derrame pericárdico. Mínimo derrame pleural bilateral asociado a focos de condensación atelectásicos bilaterales. Ateromatosis calcificada aórtica.